TC DE TÓRAX

HALLAZGOS:
Tráquea y bronquios principales permeables. En el segmento ápico posterior del lóbulo superior izquierdo se identifica densidades pleuropulmonares con múltiples calcificaciones en su espesor, de aspecto secuelar. Hacia los lóbulos inferiores se identifica algunas áreas de vidrio esmerilado de predominio periférico más marcadas a derecha algunas de las cuales delimitan lobulillos, con una pequeña área de condensación en el segmento basal posterior del lóbulo inferior. Nódulos pulmonares en: - dos en segmento apical del lóbulo superior derecho, uno de 2 mm y otro calcificado de 3 mm. -segmento anterior del lóbulo superior derecho de 3 mm. -segmento basal lateral del lóbulo inferior derecho de 2 mm. -segmento apicoposterior del lóbulo superior izquierdo, calcificado, de 3 mm. Algunas áreas de enfisema centro lobulillar aisladas en ambos lóbulos inferiores. Corazón de tamaño normal. Calcificación de arterias coronarias y algunos clips quirúrgicos de cirugía de revascularización miocárdica. No se identifica derrame pericárdico ni derrame pleural. Aorta permeable con múltiples calcificaciones parietales. No se identifica linfonodos mediastínicos mayores de 10 mm. de diámetro. Alambres de sutura esternal. Aplastamiento de las plataformas vertebrales superiores de T12 y L1.

IMPRESIÓN:
Pequeño foco de condensación en el lóbulo inferior derecho asociado a áreas de vidrio esmerilado bilaterales inespecífico que podrían corresponder a un focos de neumonia organizada Opacidad pleuropulmonar apical izquierda de aspecto secuelar. Nódulos pulmonares bilaterales. Ateromatosis cálcica de aorta y coronarias. Aplastamiento vertebral superior de T12 y L1.